Informe de TC de tórax
Hallazgos: Árbol traqueo bronquial principal permeable. Engrosamiento del intersticio peribroncovascular, de contornos nodulares hacia lóbulo inferior derecho, donde se observa también engrosamiento septal liso y pequeños nódulos parenquimatosos confluentes. Patrón septal en lingula. Se observan múltiples nódulos en el parénquima pulmonar, que son de mayor tamaño que en estudio previo. El mayor de ellos medía 20 mm y actualmente mide 27 mm. - Nódulo de 16 mm en el segmento apical del lóbulo superior izquierdo (imagen 78). - Nódulo de 8 mm en el segmento apical del lóbulo superior izquierdo (imagen 106) - Nódulo de 15 mm en el segmento apical del lóbulo superior derecho (imagen 94) - Nódulo de 11 mm en el segmento apical del lóbulo superior derecho (imagen 110) - Nódulo de 16 mm en el segmento posterior del lóbulo superior derecho (imagen 170). - Nódulo de 21 mm en el segmento posterior del lóbulo superior derecho, de bordes espiculados (imagen 158), el cual presenta hacia en su aspecto medial vidrio esmerilado y engrosamiento septal, que puede ser secundario a invasión o bloqueo linfático. - Nódulo de 27 mm en el segmento basal posterior del lóbulo inferior derecho (imagen 238). No se identifica derrame pleural. Corazón de tamaño normal. Pericardio sin alteraciones. Grandes vasos mediastínicos de trayecto y calibre conservado. Placas de ateroma cálcica coronaria y en cayado aórtico. Reservorio de quimioterapia en región pectoral izquierda, con extremo distal en vena cava superior. Adenopatías hiliares bilaterales de hasta 13 mm, paratraqueal baja derecha de 12 mm y paraaórtica de 11 mm. Adenopatía adyacente cadena mamaria interna derecha de 15 mm. Persisten lesiones escleróticas en esqueleto óseo torácico axial, esternón y arcos costales de forma bilateral. Se observan también una lesión esclerótica en la escápula izquierda.
Impresión: Nódulos pulmonares bilaterales, compatibles con implantes secundarios de primario conocido de mayor tamaño que en estudio anterior. Engrosamiento septal basal derecho que corresponde a bloqueo linfático o linfangitis carcinomatosa. Adenopatías hiliares y mediastínicas de leve mayor tamaño. Persistencia de lesiones escleróticas en esqueleto torácico compatibles con implantes secundarios.